Hallazgos: Múltiples áreas de condensación bilaterales predominantemente en lóbulos superiores, sin cambios respecto a examen previo. Nódulos pulmonares de distribución aleatoria, asociado a engrosamiento nodular subpleural y de septos interlobulillares, y focos de vidrio esmerilado de distribución difusa. Salvo la aparición de un pequeño foco nodular periferico en el lóbulo inferior izquierdo, no hay variaciones significativas respecto a estudio previo. Adenopatías axilares de hasta 14 mm de diámetro menor. Adenopatías mediastinicas en ubicación paratraqueal superior e inferior derecha, e inferior izquierda de hasta 12 mm. Nódulo de 9 mm en tejido subcutaneo de región pectoral izquierda En mediastino anterior persiste imagen de densidad de partes blandas, homogenea, probablemente en relación al timo, sin cambios. Grandes vasos mediastínicos de trayecto y calibre normal. No se observa derrame pleural. Corazón de tamaño normal.
Impresión: Control amiloidosis pulmonar sin cambios significativos con respecto a examen previo. Adenopatías axilares y mediastínicas sin cambios, al igual que la masa de partes blandas de mediastino anterior.